Informe de TC de tórax
Descripción de hallazgos: Artefacto de movimiento que limita evaluación de examen. Tráquea y bronquios principales permeables. Extensa condensación en lóbulo superior e inferior derecho con área de menor densidad que parecen estar en contexto de necrosis. También se aprecian pequeños focos de condensación en el lóbulo medio. Opacidades en vidrio esmerilado bilaterales de predominio derecho. Atelectasias subsegmentarias bibasales. Enfisema pulmonar centrolobulillar y paraseptal de predominio apical. Leve derrame pleural derecho de aspecto loculado. No se observa neumotórax. Corazón de tamaño normal. Pericardio sin alteraciones. Grandes vasos mediastínicos de trayecto conservado. Ateromatosis calcificada aórtica. No se identifica linfonodos mediastínicos aumentado de tamaño. Esqueleto torácico sin lesiones óseas traumáticas ni aspecto agresivo.
Impresión diagnóstica: Extensa condensación en lóbulo superior e inferior derecho asociadas a otras de menor tamaño en lóbulo medio compatible con proceso inflamatorio-infeccioso en evolucion.. Leve derrame pleural derecho de aspecto loculado. Enfisema pulmonar.